Tomografía computada de tórax

Hallazgos:
Examen técnicamente limitado, con regular opacificación de la arteria pulmonar y sus ramas principales. No se identifican defectos de llenado en el árbol arterial pulmonar principal. Múltiples colaterales varicosas venosas mediastínicas y en la pared torácica anterior dependientes de la vena cava superior y de las venas braquiocefálicas y subclavias. El tronco de la arteria pulmonar mide 27 mm. Grandes vasos mediastínicos de calibre conservados. Acentuada cardiomegalia, a expensas de las cámaras derechas, asociado a dilatación de la vena cava inferior. Disminución del grosor del miocardio la pared inferior con aspecto de secuelas de infarto. No se observa engrosamiento ni derrame pericárdico. Árbol traqueobronquial principal permeable. Moderado derrame pleural derecho, asociado a atelectasias pasivas. Atelectasia parcial del lóbulo medio. No se observa focos de condensación ni nódulos sospechosos. Esqueleto torácico sin evidencia lesión ósea traumática ni destructiva. Osificación de ligamento longitudinal anterior sugerente de hiperostosis idiopática difusa de columna dorsolumbar. Aumento de densidad del tejido adiposo subcutáneo, con aspecto de edema. Vesícula distendida, con cálculos en su interior. Ascitis.

Impresión:
Examen sin evidencia tromboembolismo pulmonar. Cardiomegalia con dilatación de las cámaras derechas y de la vena cava inferior, que puede estar en contexto de insuficiencia cardíaca derecha. Signos de infarto antiguo de pared inferior Derrame pleural moderado a derecha y mínimo a izquierda. Colecistolitiasis. Ascitis.